TOMOGRAFÍA COMPUTADA DE TÓRAX

HALLAZGOS:
Examen técnicamente adecuado, con buena opacificación de la arteria pulmonar y sus ramas. No se observan defectos de llene en el árbol arterial pulmonar compatibles con trombos. Tronco de arteria pulmonar de 25 mm de diámetro. Cámaras cardíacas de tamaño conservado, con relación VD/VI menor a 1. Grandes vasos mediastínicos sin alteraciones. No se observan adenopatías mediastínicas. Árbol traqueo-bronquial principal permeable. Opacidades parenquimatosas posteriores secundarias a hipoventilación. Banda atelectásica en la língula. Nodulo sólido de 5 mm en el segmento anterior del LSI Linfonodos poligonal de 4 mm en relación a la cisura media derecha.Superficies pleurales y pericardio sin alteraciones. Esqueleto torácico sin lesiones traumáticas ni destructivas.

IMPRESIÓN DIAGNÓSTICA:
Examen negativo para tromboembolismo pulmonar. Nódulo pulmonar en el lóbulo superior izquierdo, indeterminado